HALLAZGOS:
Examen técnicamente limitado por artefacto de movimiento, con buena opacificación de la arteria pulmonar y sus ramas principales. Se observa un defecto de llene central en una rama subsegmentaria en el segmento anterior del lóbulo superior derecho, compatible con tromboembolismo agudo. No se observa otros defectos de llene en el árbol arterial pulmonar compatibles con trombos, en este examen limitado. Tronco de la arteria pulmonar de 37 mm de diámetro. Cámaras cardiacas de tamaño conservado, con relación VD/VI < 1. Pericardio sin alteraciones. Defecto de llene compatible con trombo en la vena yugular derecha, sin cambios. El resto de los grandes vasos mediastínicos sin alteraciones. No se observan linfonodos mediastínicos aumentados de tamaño. Árbol traqueo-bronquial principal permeable. Pulmones hipoinsuflados. Leve derrame pleural bilateral, asociado a atelectasias pasivas de ambos lóbulos inferiores. Focos de condensación y atelectasia de ambos lóbulos inferiores y atelectasia lingular, sin cambios. Sonda transesofágica avanzada al abdomen. Resto del estudio sin variaciones significativas.

IMPRESIÓN:
Tromboembolismo pulmonar subsegmentario derecho. Dilatación del tronco de la arteria pulmonar, sin cambios. Trombosis de la vena yugular derecha, sin cambios. Resto del estudio sin variaciones significativas.